INFORME DE TC DE TÓRAX
HALLAZGOS: Árbol traqueo bronquial principal permeable. Acentuada alteración difusa de la arquitectura pulmonar caracterizada por panal de distribución preferente en basal y periférica, engrosamiento de septos interlobulillares, escasa opacidad en vidrio esmerilado (no como hallazgo predominante), y bronquiectasias por tracción. Superficies pleurales normales, sin derrame pleural. Pericardio fino y sin derrame. El tronco de arteria pulmonar mide 33 mm. Aorta torácica de calibre conservado, calcificación moderada del arco aórtico y arterias coronarias. Corazón de tamaño normal.
IMPRESIÓN: Enfermedad pulmonar difusa fibrosa de patrón consistente con UIP. Dilatación del tronco de arteria pulmonar.